TC de tórax
Hallazgos: Árbol traqueo-bronquial principal permeable. Pulmones de volumen conservado. En los segmentos basales posteriores del lóbulo inferior izquierdo se observa opacidades en vidrio esmerilado. Además se aprecian atelectasias subsegmentarias en ambas bases pulmonares. Superficies pleurales y pericardio sin alteraciones. Corazón de tamaño normal. Grandes vasos mediastínicos de trayecto y calibre normales. No se observan linfonodos mediastínicos aumentados de tamaño. Fractura del tercio distal de la clavícula derecha, con desplazamiento anterior del fragmento distal.
Impresión: Las opacidades en vidrio esmerilado basales izquierdas pueden corresponder a focos de contusión pulmonar en contexto traumático, otra posibilidad son zonas hipoventiladas..Atelectasias subsegmentarias bibasales. Fractura de clavícula derecha.